Informe de TC de tórax
Descripción de hallazgos: Vía aérea principal permeable. Atelectasias en banda bibasales. No se observa focos de condensación ni nódulos pulmonares. Mínimo derrame pleural bilateral. Tiroides aumentada de tamaño, con densidad heterogénea. Grandes vasos mediastínicos permeables y de calibre normal. Corazón de tamaño normal, leve derrame pericárdico. Sonda marcapasos yugular derecha con extremo distal en el plano de la válvula pulmonar. Catéter central periférico derecho con extremo distal en vena cava superior. Sin lesiones óseas de carácter agresivo. No se observaron adenopatías. Las porciones visibles de las glándulas submandibulares presentan hipercaptación heterogénea del medio de contraste, hallazgo inespecífico, que pudiera estar en contexto de una sialoadenitis.
Impresión: Derrame pleural laminar bilateral y leve derrame pericárdico. Bocio difuso.